TC DE TÓRAX
HALLAZGOS: Vía aérea principal permeable. No se observa focos de condensación ni nódulos pulmonares sospechosos. Patrón reticular pulmonar bilateral de distribución periférica, con leve predominio basal, asociado a tenue vidrio esmerilado y algunas bronquiolectasias por tracción, sin panalización. No se observa derrame pleural. Superficie pleural lisa. Grandes vasos mediastínicos de calibre conservado. Calcificaciones parietales. Corazón de tamaño normal. No se observa derrame pericárdico. Extensas calcificaciones en el trayecto de las arterias coronarias. No se observa adenopatías mediastínicas. Algunos linfonodos hiliares derechos calcificados. Esqueleto torácico sin lesiones infiltrativas.
IMPRESIÓN: Enfermedad pulmonar difusa con elementos de fibrosis, con patrón de posible UIP. Ateromatosis aortocoronaria.